INFORME DE TC DE TÓRAX
DESCRIPCIÓN DE HALLAZGOS: Examen técnicamente adecuado, con buena opacificación de la arteria pulmonar y sus ramas. No se observan defectos de llene en el árbol arterial pulmonar compatibles con trombos. Tronco de la arteria pulmonar de 25 mm de diámetro. Cámaras cardiacas de tamaño conservado, con relación VD/VI < 1. Grandes vasos mediastínicos sin alteraciones. No se observan linfonodos mediastínicos aumentados de tamaño. Superficies pleurales y pericardio sin alteraciones. Árbol traqueo-bronquial principal permeable. Atelectasias subsegmentarias en segmentos basales posteriores. No se observa imágenes de condensación ni nódulos pulmonares sospechosos mayores de 6 mm. Esqueleto torácico sin lesiones infiltrativas evidentes.
IMPRESIÓN DIAGNÓSTICA: Examen sin evidencias de tromboembolismo pulmonar.